Descripción de hallazgos:
Examen limitado por artefactos de movimiento del paciente. Tubo traqueal 19 mm de la carina, el cuff impresiona sobredistendido. Tráquea y bronquios principales permeables. Atelectasia de gran parte del LSI. Atelectasia completa del lóbulo inferior derecho. No se observa nódulos mayores a 4 mm. Superficies pleurales y pericardio sin alteraciones. Corazón de tamaño normal. Grandes vasos mediastínicos de trayecto y calibre normales. Adenopatías prevasculares izquierdas de hasta 11 mm y cervicales bajos de predominio a izquierda, de hasta 14 mm. Esqueleto torácico sin lesiones traumáticas ni destructivas evidentes. Sobredistensión gástrica por gas.

Impresión:
Atelectasia lobar inferior derecha y parcial del lóbulo superior izquierdo. Adenopatías prevasculares izquierdas y cervicales inferiores, inespecíficas. Tubo traqueal en posición baja.